TC de tórax
Hallazgos: Vía aérea principal permeable. Tubo traqueal bien situado, a 39 mm de la carina. Se ha resuelto casi totalmente el vidrio esmerilado difuso bilateral, sin embargo, el compromiso pulmonar actualmente corresponde a extensos focos de condensación que comprometen casi la totalidad de los lóbulos inferiores, gran parte del lóbulo superior izquierdo, lóbulo medio y focos periféricos en el lóbulo superior derecho, que se acompañan de disminución de volumen del parénquima y acentuada dilatación bronquial. Grandes vasos mediastínicos de calibre normal. Corazón de tamaño normal, no se observa derrame pericárdico. Derrame pleural izquierdo laminar. No se observa neumotórax. Linfonodos mediastínicos paratraqueales inferiores de hasta 11 mm. Sonda enteral avanzada a estómago. Catéter central periférico derecho con extremo distal insinuado en vena cava superior y catéter supraclavicular derecho con extremo en aurícula derecha, casi a nivel del plano tricuspídeo. Sin lesiones óseas de carácter agresivo. Costilla cervical bilateral, como variante anatómica. Tubo pleural derecho con extremo distal en el receso costofrénico anterior. Disminución difusa de la densidad hepática, compatible con esteatosis.
Impresión diagnóstica: Evolución del extenso compromiso pulmonar multifocal a condensaciones con signos de organización.